Informe de TC de tórax
Descripción de hallazgos: Vía aérea principal permeable. Han aparecido tres pequeñas nódulos sólidos de hasta 3 mm en el segmento anterior del lóbulo superior derecho. Nódulo sólido del lóbulo medio de 5 mm no presenta cambios de forma ni tamaño. Pequeños nódulos calcificados bilaterales. Banda atelectásica de la língula. No se observa derrame pleural. Corazón de tamaño normal. Extensas calcificaciones de las arterias coronarias. No se observa derrame pleural. Dilatación del tronco pulmonar, mide 38 mm, sin cambios respecto a estudio previo. Aorta de calibre normal con extensas calcificaciones parietales. Linfonodo paratraqueal superior izquierdo de menor tamaño que en estudio previo, actualmente mide 9 mm. Esqueleto torácico sin lesiones traumáticas ni destructivas. Cambios degenerativos de la columna dorsal. Lesión de estirpe lipomatosa dorsal inferior izquierda presente en estudios previos desde el año 2009 sin cambios de tamaño y que ha desarrollado gruesas calcificaciones en su región central. Hallazgos: No se observan signos de enfermedad pulmonar intersticial. Bandas atelectásicas subsegmentarias basales. Banda atelectásica lingular. Dilatación de la arteria pulmonar que puede estar en contexto hipertensión pulmonar Ateromatosis aortocoronaria.